TC de tórax
Hallazgos: En el territorio vascular pulmonar no se observan defectos de llene que sugieran trombo embolismo. El tronco de la arteria pulmonar mide 2.5 cm y la región ventrículo derecho-ventrículo izquierdo es menor de 1. Ateromatosis aórtica y de arterias coronarias. Corazón de tamaño normal. Linfonodos mediastínicos aumentados de tamaño de hasta 12 mm de diámetro en situación paratraqueal superior e inferior derecha. Bronquios principales permeables. Enfisema centro lobulillar y paraseptal. En ambos lóbulos inferiores se observan focos de relleno alveolar que comprometen principalmente la regiones posteriores asociado a nódulos centro lobulillares que se distribuyen en estos lóbulos y también en el lóbulo medio y língula. Se observa también pequeño foco de condensación en segmento posterior del lóbulo superior derecho y apico posterior del izquierdo. No se visualiza derrame pleural.
Impresión diagnóstica: Examen negativo para tromboembolismo pulmonar. Enfisema pulmonar. Los focos de relleno alveolar visualizados son compatibles con neumonia multifocal.